TC de tórax

Hallazgos:
Árbol traqueo-bronquial principal permeable. Leve dilatación bronquial cilíndrica basal bilateral. Pulmones sin imágenes de condensación. Pequeños granulomas calcificados. No se observan nódulos sospechosos. Cambios fibróticos en relación a espondilosis dorsal en el lóbulo inferior derecho. Superficies pleurales y pericardio sin alteraciones. Corazón de tamaño normal. Grandes vasos mediastínicos de trayecto y calibre normales. Calcificaciones parietales aórticas y de arterias coronarias. No se observan linfonodos mediastínicos aumentados de tamaño. Esqueleto torácico sin lesiones traumáticas ni infiltrativas evidentes.

Impresión diagnóstica:
Examen sin hallazgos sugerentes de diseminación secundaria en el tórax. Bronquiectasias cilíndricas basales. Aterosclerosis aórtica y coronaria.